Informe de TC de tórax
Hallazgos: Árbol traqueo-bronquial principal permeable. No se identifican, sin imágenes de condensación ni nódulos pulmonares mayores 5 mm de diámetro. Atelectasia pasiva del lóbulo inferior izquierdo Moderado a severo derrame pleural izquierdo loculado. Se identifican al múltiples lesión solidas heterogéneas, que realzan con el medio contraste en mediastino y pleural derecha. La más grande de ellas de aproximadamente 47 x 67 x 51 mm en sus ejes transversal, anteroposterior y longitudinal con epicentro en el mediastino medio que impresiona comprometer la pleura, pericardio y ventrículo izquierdo. Una segunda lesión inmediatamente inferior a esta de 13 x 8 mm de diámetro sus ejes transversal y anteroposterior respectivamente, que impresiona comprometer pleural, pericardio y ápex cardíaco. La tercera lesión de mayor tamaño se ubica en la pleura costal izquierda mide aproximadamente 25 x 12 mm en sus diámetros anteroposterior y transversal respectivamente. Otras Múltiples pequeñas lesiones nodulares que realzan con el uso del medio contraste en la pleura costal derecha, probablemente metastásicas. No se identifica derrame pericárdico. Corazón de tamaño normal. Grandes vasos mediastínicos de trayecto y calibre normales. Linfonodo subcarinal de 11 mm de diámetro, resto de linfonodos mediastínicos encuentran prominentes, linfonodos de la mamaria interna izquierda se encuentran aumentados de tamaño el más grande de ellos de 7 mm de diámetro. Esqueleto torácico sin lesiones, apical ni destructivas evidentes.
Impresión: Múltiples lesiones sólidas en pleura costal izquierda y mediastino medio con las características descritas de probable origen neoplásico considerar dentro de los diagnósticos diferenciales sarcoma y metástasis. Moderado a severo derrame pleural izquierdo loculado. Adenopatías de la cadena mamaria izquierda y subcarinal asociado a múltiples linfonodos mediastínicos prominentes. Atelectasia pasiva del lóbulo inferior derecho.